Informe de TC de tórax
Antecedentes: Tos crónica, elevación de VHS.
Hallazgos: Leve artefacto de movimiento respiratorio. Vía aérea principal permeable. No se observa focos de condensación. Opacidades reticulares y en vidrio esmerilado bilaterales de distribución periférica y predominio en los lóbulos inferiores, asociadas a algunas bronquiolectasias por tracción. No se observa panalización. Pequeño nódulo calcificado de 2 mm en el lóbulo medio, benigno. Nódulo de 3 mm en el segmento basal lateral del lóbulo inferior derecho (imagen 105). Nódulo sólido de 8 mm en el segmento basal posterior del lóbulo inferior derecho (imagen 110) Nódulo de 7 mm en el segmento basal lateral del lóbulo inferior izquierdo (imagen 132). No se observa derrame pleural. Tronco de la arteria pulmonar aumentado de calibre, mide 35 mm. Aorta de calibre normal, con calcificaciones parietales. Corazón levemente aumentado de tamaño. Calcificaciones en arterias coronarias. No se observa derrame pericárdico. Linfonodos mediastínicos de tamaño normal. Hernia hiatal por deslizamiento. Hernias diafragmáticas posteriores con contenido adiposo. Tiroides heterogénea, con pequeñas imágenes nodulares hipodensas. Esqueleto torácico sin lesiones destructivas.
Impresión diagnóstica: Enfermedad pulmonar difusa, con elementos de fibrosis, con patrón de posible UIP. Nódulos pulmonares bilaterales de naturaleza indeterminada. Aumento de calibre del tronco arteria pulmonar, que puede traducir hipertensión pulmonar. Ateromatosis aortocoronaria. Hernia hiatal por deslizamiento.